Informe de TC de tórax

Antecedentes:
Control de aneurisma aórtico. Se cuenta con estudio del 16 de abril de 2020 para comparar.

Descripción de hallazgos:
Válvula aórtica de morfología bicúspide, con fina calcificación en uno de sus velos, sin engrosamiento significativo. Leve dilatación de la aorta ascendente, alcanzando un calibre máximo de 42 mm en su segmento proximal, lo cual no ha variado significativamente respecto al estudio previo. Su menor calibre se localiza en el istmo aórtico, donde mide 19 x 16 mm. No se identifican imágenes de disección, hematomas intramurales ni placas ateromatosas significativas en el segmento torácico. Algunas placas ateromatosas calcificadas en segmentos visibles de la aorta abdominal. Troncos supraaórticos permeables y de calibre habitual. Como variante anatómica se observa arteria una subclavia izquierda aberrante de curso retroesofágico y también existe origen de la arteria vertebral izquierda desde el arco aórtico. Medidas de la raíz aórtica y aorta torácica: Anillo 21 x 20 mm. Región sinusal 29 x 36 mm. Unión de la región sinusal con la aorta ascendente de morfología tubular, mide 38 x 32 mm. Aorta ascendente proximal: 41 x 42 mm (calibre máximo). Aorta ascendente distal: 35 x 35 mm. Arco aórtico: 29 x 28 mm. Istmo aórtico: 16 x19 mm (calibre mínimo). Aorta descendente proximal 19 x 19 mm, en tercio medio 19 x 18mm y a nivel de la unión toracoabdominal 17 x 18 mm. Tronco de la arteria pulmonar de calibre normal. Corazón de tamaño normal. Pericardio fino, sin derrame. Superficies pleurales sin alteraciones. Vía aérea central principal permeable. No identifico focos de condensación ni nódulos pulmonares sospechosos. No se observan adenopatías mediastínicas ni hiliares. Esqueleto torácico sin lesiones de carácter agresivo.

Impresión:
Válvula aórtica bicúspide. Leve dilatación de la aorta ascendente, estable. Arteria subclavia izquierda aberrante. Ateromatosis de la aorta abdominal.